Informe de TC de tórax

Hallazgos:
Tráquea y bronquios principales permeables. Estructuras vasculares mediastínicas de trayecto y calibre normales. Algunos linfonodos mediastínicos y cervicales inferiores aumentados de tamaño. Numerosos focos de atenuación en de esmerilado bilaterales, comprometiendo todo los lóbulos pulmonares, de distribución predominantemente periférica, algunos con patrón en empedrado. Bandas atelectásicas subsegmentarias. No se observa derrame pleural. Corazón de tamaño normal. No se observa derrame pericárdico.

Impresión diagnóstica:
Hallazgos compatibles con neumonía multifocal con patrón típico COVID 19